Informe de TC de tórax

Hallazgos:
Vía aérea principal permeable. Engrosamiento de las paredes bronquiales en forma difusa. Han aparecido focos de condensación parcheados predominantemente periféricos que comprometen todos los lóbulos pulmonares a excepción del LSI, con discreto halo en vidrio esmerilado marginal. Se asocian a pequeñas opacidades nodulares centrolobulillares en vidrio esmerilado de predominio en lóbulos superiores, algunos con distribución en árbol en brote en LSI. Enfisema paraseptal substancial con bulas de hasta 32 mm, y trazas de centroacinar, estable. Superficies pleurales sin alteraciones. Corazón de tamaño normal. Calcificaciones coronarias. Leve derrame pericárdico. Grandes vasos mediastínicos de trayecto y calibre conservado. Placas de ateroma calcificadas en el arco aórtico, aorta descendente y en vasos supraaórticos. No se observan linfonodos mediastínicos aumentados de tamaño. Esqueleto torácico sin lesiones de aspecto agresivo.

Impresión diagnóstica:
Han aparecido focos de condensación y nódulos centrolobulillares bilaterales, de aspecto inflamatorio-infeccioso. Considerar micobacterias y aspergilosis invasiva dentro del diagnóstico diferencial. Leve derrame pericárdico. Resto sin cambios significativos que consignar.